Informe de TC de tórax
Hallazgos: Tras la administración del medio de contraste yodado, se obtuvo adecuada opacificación del tronco y las ramas de la arteria pulmonar hasta el nivel subsegmentario. La arteria pulmonar mide hasta 27 mm a nivel del tronco. Dudoso defecto de llenado luminal distal a la rama para el segmento basal lateral del LII. Cámaras cardiacas de tamaño conservado, con relación ventrículo derecho/ventrículo izquierdo menor a 1. Electrodo de marcapasos subclavio izquierdo, con extremo distal en aurícula derecha. No se observa derrame pericárdico. Aorta torácica y grandes vasos de calibre conservado, sin alteraciones. Árbol tráqueo-bronquial principal permeable. Tubo endotraqueal con su extremo distal situado a 6.1 cms de la carina. Campos pulmonares hipoinsuflados con atelectasia de los segmentos basales del lóbulo inferior derecho. Derrame pleural bilateral de leve cuantía, de predominio derecho, con catéter tipo pigtail situado en seno costofrénico izquierdo. No se observa linfonodos mediastínicos aumentados de tamaño. Sonda enteral con extremo distal insinuado en antro gástrico. Fractura tipo burst del cuerpo vertebral T2, asociada a espondilolisis y a anterolistesis de T1 sobre T2, con fragmentos óseos ocupando el canal vertebral.
Impresión: Defecto de llene compatible con tromboembolismo pulmonar en rama para segmento basal lateral del LII, sin signos de sobrecarga ventricular derecha ni hipertensión pulmonar. Fractura inestable de vértebra T2 con anterolisis de T1 sobre T2 , sin cambios. Atelectasia segmentaria basal derecha. Derrame pleural bilateral leve. /addendum 11-Apr-12 Addendum creado por [NOMBRE] Addendum: En reevaluacion de las imágenes se advierte oclusión por material hipodenso de los tres bronquios lobares del pulmon derecho, se comenta hallazgos a medico tratante.